Tomografía computada de tórax
Antecedentes: Fibrosis pulmonar. No se cuenta con imágenes previas.
Descripción de hallazgos: Tráquea y bronquios principales permeables. Extenso compromiso pulmonar bilateral caracterizado por vidrio esmerilado parcheado, peribroncovascular, de predominio basal, asociado a bronquiectasias y bronquiolectasias por tracción y opacidades reticulares, sin panalización, con algunas lobulillos, especialmente en el pulmón izquierdo, de menor densidad del parénquima. Leve enfisema pulmonar paraseptal. Nódulos subpleurales derechos, posiblemente linfonodos intrapulmonares, el mayor de 9 mm en la cisura mayor. No se observa derrame pleural. Grandes vasos mediastínicos de calibre normal, la arteria pulmonar mide 28 mm. Calcificación tenue de la pared aórtica. Corazón de tamaño normal. Linfonodos mediastínicos paratraqueal inferior derecho y subaórtico de hasta 10 mm. Sin lesiones óseas de carácter destructivo. Pequeña hernia hiatal por deslizamiento. Disminución difusa de la densidad hepática, compatible con esteatosis. Nódulo hepático izquierdo hipodenso de 16 mm, pudiera corresponder a quiste. Nódulo suprarrenal izquierdo de aproximadamente 15 mm.
Impresión: Enfermedad pulmonar difusa extensa fibrosante, inconsistente con UIP. Entre las posibilidades diagnósticas considerar enfermedad colágeno - vascular y neumonitis por hipersensibilidad. Leve enfisema pulmonar. Ateromatosis aórtica. Adenopatías mediastínicas. Hernia hiatal.